Tomografía computada de tórax
Hallazgos: Vía aérea principal permeable. No se observan focos de condensación. Pequeños nódulos pulmonares bilaterales, con uno de mayor tamaño de hasta 6 mm en segmento posterior del LSD, sin aumento de tamaño. Inclusive algunas de las opacidades nodulares más pequeñas ya no son evidentes en estudio actual. No han aparecido nuevos nódulos sospechosos. Atelectasias subsegmentarias en língula y bibasales. Superficies pleurales y pericardio sin alteraciones. No se observa derrame pleural. Grandes vasos mediastínicos de calibre conservado. Origen de la arteria vertebral izquierda del arco aórtico como variante anatómica. Corazón de tamaño normal. Linfonodos mediastínicos de tamaño normal. Linfonodo calcificado paratraqueal derecho. Esqueleto torácico sin lesiones destructivas evidentes.
Impresión diagnóstica: Pequeños nódulos pulmonares bilaterales estables, respecto a control de marzo de 2014 y agosto de 2016.